TC de tórax

Descripción de hallazgos:
Estenosis de tráquea superior con diámetro de hasta 6 mm, inferior a la cual se observa prótesis traqueal con contenido endoluminal y cuyo extremo distal se posiciona en la carina. Contenido en bronquio fuente derecho e imagen de impactación mucosa en bronquio del segmento basal posterior del lóbulo inferior derecho. Resto de los bronquios segmentarios permeables. Atelectasias en ambas regiones apicales de lóbulos superiores asociado a conglomerado de nódulos calcificados, de aspecto residual. Granulomas calcificados. Bronquiectasias quísticas agrupadas en el segmento basal posterior del lóbulo inferior derecho. Tenues opacidades en vidrio esmerilado en língula, sin cambios. Atelectasia parcial del lóbulo inferior izquierdo, asociado a leve derrame pleural y neumotórax, tabicado, sin cambios significativos. Pericardio fino, sin derrame. Corazón de tamaño normal. Grandes vasos mediastínicos de trayecto y calibre conservado.. Filtro de vena cava inferior. Calcificaciones en vasos coronarios, aorta torácica y vasos supraaórticos. Algunos linfonodos calcificados en mediastino sin cambios. No han aparecido adenopatías. Suturas metálica en relación a fracturas de arcos posteriores de la sexta, séptima y octava costilla izquierda. Fracturas de aspecto reciente del 3º al 6º arcos costales anteriores derechos e imagen de impactación del extremo distal del cuerpo esternal. También en relación con algunas uniones costo-condrales anteriores izquierdas se observan signos sugerentes de fractura. Resto sin cambios.

Impresión:
Fracturas costales anteriores derechas e izquierdas y del extremo distal del cuerpo esternal, de aspecto reciente. Contenido endoluminal en bronquio fuente derecho e imagen de impactación mucosa en segmento basal posterior del LID. Resto del estudio sin cambios.